TC DE TÓRAX
HALLAZGOS: Árbol traqueo-bronquial permeable. No se observa imágenes de condensación. Nódulos calcificados en el LSD, benignos. Nódulos de morfología triangular en relación a la cisura menor de 3 mm y a la cisura mayor izquierda de 6 mm, sin cambios, con aspecto de linfonodos intrapulmonares. Pequeño nódulo de 2 mm en el segmento basal lateral LII, estable (imagen 241). No han aparecido otros nódulos. Banda parenquimatosa residual basal posterior izquierda. Superficie pleural y pericárdico sin alteraciones. Corazón de tamaño normal. Calcificaciones en paredes aorticas. Grandes vasos mediastínicos de calibre y trayecto normal. No se observa linfonodos mediastínicos aumentados de tamaño, algunos calcificados paratraqueales inferiores derechos. Esqueleto sin lesiones traumáticas ni infiltrativas. Pequeña hernia hiatal por deslizamiento.
IMPRESIÓN: Pequeño nódulo pulmonar del lóbulo inferior izquierdo, de naturaleza indeterminada, sin cambios. Ateromatosis aórtica. Hernia hiatal.